TOMOGRAFÍA COMPUTADA DE TÓRAX

HALLAZGOS:
Tráquea y bronquios principales permeables. Pulmones adecuadamente insuflados. No se observan focos de condensación. Discretas atelectasias subsegmentarias en lóbulo medio. Moderado enfisema, homogénea, de distribución centro-acinar. Nódulos pulmonares descritos en examen previo en lóbulo superior derecho y lóbulo inferior izquierdo se observan actualmente de igual tamaño y características al examen previo. Nódulos calcificados bilaterales, menores a 5 mm, de aspecto benigno, asociado al ganglio subcarinal calcificado. Pleuras y pericardio de aspecto normal. Corazón de tamaño normal. Linfonodos mediastínicos e hiliares de tamaño normal. Esqueleto torácico sin lesiones traumáticas ni infiltrativas evidentes.

IMPRESIÓN:
Nódulos pulmonares estables en tamaño. Enfisema pulmonar.